TC de tórax

Descripción de hallazgos:
Sospecha de tromboembolismo pulmonar, Obs isquemia mesentérica. Peritonitis secundaria a perforación colónica operada. Hallazgos. Adecuado contraste de la arteria pulmonar y sus ramas, no se observa defectos de llene sugerentes de trombos. El tronco de la arteria pulmonar mide 29 mm. Corazón aumentado de tamaño por dilatación del VI. No se observa derrame pericárdico. Aorta torácica permeable y de calibre normal. Ascenso de la cúpula frénica derecha. Leve derrame pleural bilateral. Atelectasia parcial de los lóbulos inferiores. Vía aérea principal permeable, con secreciones en el bronquio fuente izquierdo que ocluyen casi completamente el bronquio lobar inferior. Tubo traqueal en bronquio fuente derecho. No se observa condensaciones ni nódulos de morfología sospechosa. Catéter central derecho con extremo insinuado vena cava superior. Sonda enteral avanzada a abdomen. Sin lesiones óseas de carácter agresivo.

Impresión diagnóstica:
Sin evidencia de tromboembolismo pulmonar. Derrame pleural bilateral. Intubación monobronquial derecha. Dilatación ventricular izquierda.